TC de tórax
Hallazgos: El neumotórax izquierdo ha aumentado en forma significativa, observándose colapso completo del pulmón izquierdo, con leve desviación de la tráquea y grandes vasos mediastínicos a derecha. Se observan múltiples tabiques en el espacio pleural. No se identifica neumotórax a derecha. Se ha resuelto el derrame pleural a derecha, sin embargo persiste engrosamiento pleural y material de pleurodesis. No hay derrame pleural a izquierda. Catéter con reservorio en pared torácica derecha, sin cambios. Se ha retirado el catéter subclavio izquierdo. Árbol traqueo-bronquial principal permeable. Nódulo paracisural derecho de 5 mm, sin cambios. La opacidad triangular periférica basal derecha, ha disminuido de tamaño. No se observan adenopatías mediastínicas. Persiste un nódulo sólido adyacente a la pared anterior del tórax de 16 mm. Resto sin variaciones significativas.